Hallazgos: Examen técnicamente adecuado, con buena opacificación de la arteria pulmonar y sus ramas. No se observan defectos de llene en el árbol arterial pulmonar compatibles con trombos. Tronco de la arteria pulmonar de 26 mm de diámetro. Cámaras cardiacas de tamaño conservado, con relación VD/VI < 1. Pericardio sin alteraciones. Grandes mediastínicos de trayecto y calibre conservado. Placas de ateroma calcicas en vasos supraaórticos, arco aórtico y aorta descendente. Ateromatosis coronaria. Vía aérea principal permeable. Múltiples nódulos y masas pulmonares bilaterales de distribución azarosa con compromiso de todos los lóbulos, sin cambios significativos. Derrame pleural bilateral moderado, mayor a izquierda y de similar cuantía respecto a examen previo, con signos de loculación en ambos campos pulmonares. Tubo de drenaje pleural izquierdo con extremo distal en loculación basal con contenido residual. Atelectasias de los segmentos basales bilaterales, con respecto parcial del basal superior derecho. Extensa masa mediastínica superior derecha , sin cambios significativos. Múltiples linfonodos mediastínicos aumentados de tamaño, el mayor para-aórtico de 27 mm. Resto del examen sin cambios.
Impresión: Examen sin evidencias para TEP. Derrame pleural bilateral moderado con signos de loculación y tubo de drenaje pleural en lóculo basal izquierdo con contenido residual. Resto del examen sin cambios significativos.